Descripción de hallazgos:
Árbol traqueo bronquial principal permeable. No se observan focos de condensación ni nódulos mayores a 5 mm. Escasas opacidades reticulares subpleurales en aspecto más inferior del lóbulo medio e inferior derecho, inespecíficas. Fina banda atelectásica subsegmentarias izquierda. Superficie pleural sin alteraciones. Silueta de tamaño normal. Engrosamiento pericárdico de contorno liso de hasta 4 mm, sin calcificaciones, de similar magnitud que en estudios previos. Grandes vasos mediastínicos de trayecto y calibre conservado. El tronco de la arteria pulmonar mide 23 mm. No se observan linfonodos mediastínicos aumentados de tamaño. Adenopatías axilares derechas de hasta 16 mm. Esqueleto torácico sin lesiones infiltrativas ni traumáticas.

Impresión:
Control de síndrome de pulmón encogido sin cambios. Engrosamiento pericárdico. Adenopatías axilares derechas.